TC de tórax

Hallazgos:
Tráquea y bronquios principales permeables de calibre normal. Pulmones de volumen y arquitectura normal, sin evidencia de enfermedad pulmonar difusa. Corazón y vasos del mediastino de calibre y trayecto normal, timo de tamaño adecuado para la edad del paciente. No se demostró adenopatías. No observo derrame pleural ni pericárdico.

Impresión diagnóstica:
Sin hallazgos de significado patológico.